Tomografía computada de tórax

Hallazgos:
Tráquea y bronquios principales permeables. Parénquima pulmonar de volumen y arquitectura normal, sin evidencia de compromiso intersticial. Finas atelectasias subsegmentarias en lóbulo medio y lóbulo inferior izquierdo. Superficies pleurales, pericardio sin alteraciones. Corazón y grandes vasos mediastínicos de calibre y trayecto normal, no observo alteraciones esofágicas en este estudio. No hay adenopatías mediastínicas. La estructura ósea del tórax no muestra lesiones destructivas.

Impresión:
Sin hallazgos de significado patológico.